INFORME DE TC DE TÓRAX
HALLAZGOS: Árbol traqueo-bronquial principal permeables. Pulmones adecuadamente insuflados, sin imágenes de condensación. Finas opacidades reticulares periféricas en segmentos posteriores del lóbulo inferior derecho. No se observan nódulos pulmonares mayores a 2 mm. Superficies pleurales y pericardio sin alteraciones. Corazón de tamaño normal. Grandes vasos mediastínicos de trayecto y calibre conservado. El tronco de la arteria pulmonar mide 24 mm, la aorta ascendente 34 mm y la aorta descendente 23 mm. No se observa linfonodos mediastínicos aumentados de tamaño. No se observa lesiones óseas destructivas en el esqueleto torácico.
IMPRESIÓN DIAGNÓSTICA: Examen sin hallazgos significativos.